INFORME DE TC DE TÓRAX
DESCRIPCIÓN DE HALLAZGOS: Examen limitado por artefacto de movimiento respiratorio. Árbol traqueo-bronquial principal permeable. Pulmones adecuadamente insuflados, sin imágenes de condensación ni nódulos sospechosos. Material de sutura en la periferia de los segmentos superiores de los lóbulos inferiores, asociado a algunas opacidades de aspecto residual, sin cambios significativos. No se identifica derrame pleural. Corazón de tamaño normal. Ateromatosis de arterias coronarias. Pericardio sin alteraciones. Grandes vasos mediastínicos de trayecto y calibre normales. Ateromatosis aórtica y de troncos supra aórticos. No se observan linfonodos mediastínicos aumentados de tamaño. Pequeños linfonodos mediastínicos calcificados. Fracturas antiguas costales anteriores bilaterarles. Cambios degenerativos de la columna dorsal. Imagen sugerente de calcificación del ligamento longitudinal anterior.
IMPRESIÓN: Control de cáncer de colon, sin evidencia de compromiso intratorácico. Ateromatosis aorto-coronaria y de troncos supraaórticos.